TC DE TÓRAX
DESCRIPCIÓN DE HALLAZGOS: Tráquea y bronquios principales permeables. Engrosamiento difuso de las paredes bronquiales, con impactaciones mucosas en la vía aérea distal de los lóbulos inferiores. Tenues densidades nodulares mal definidas centrolobulillares periféricas y en vidrio esmerilado en el lóbulo inferior derecho. No se observa imágenes de condensación ni nódulos sospechosos. Grandes vasos mediastínicos de trayecto y calibre normal. Calcificaciones parietales en el arco aórtico. Leve enfisema pulmonar de predominio paraseptal. No se observa derrame pleural. Cisura de la vena ácigos, como variante anatómica. No se observa linfonodos mediastínicos aumentados de tamaño. Corazón de tamaño normal. Sin derrame pericárdico. Esqueleto torácico sin lesiones infiltrativas ni traumáticas. Calcificación puntiforme en la región mamaria derecha.
IMPRESIÓN DIAGNÓSTICA: Enfisema pulmonar leve. Signos inflamatorios de la vía aérea distal en el lóbulo inferior derecho. Ateromatosis aórtica.